TC de tórax
Hallazgos: Árbol tráqueo bronquial principal permeable. Escaso enfisema paraseptal apical derecho. No se observan focos de condensación ni nódulos mayores a 4 mm. Nódulos calcificados bilaterales, sin relevancia patológica. Cambios de aspecto cicatricial - post actínicos bi basales, sin cambios. Corazón de tamaño normal. Grandes vasos mediastínicos de trayecto y calibre conservado. Placas de ateromas aórticas y coronarias. No se observan linfonodos mediastínicos aumentados de tamaño. No se observan lesiones óseas traumáticas ni destructivas. Ascenso esófago anastomosis, amplia. Linfonodos prominentes en el grupo IV cervical izquierdo.
Impresión: Examen sin evidencias de diseminación intra torácica de primario conocido. Cambios de aspecto residual en ambos lóbulos inferiores, sin cambios. Ateromatosis aórtica y de vasos coronarios.